Tomografía computada de tórax

Hallazgos:
Árbol traqueo-bronquial principal permeable. Ha disminuido significativamente el patrón de vidrio esmerilado bilateral, actualmente es leve peribroncovascular, mayor en lóbulos superiores asociado, de los focos de condensación que debe peribroncovasculares de la misma distribución y leve dilatación bronquiolar. Nódulo sólido de 7 mm en segmento superior del LII, sin cambios. Otros nódulos no mayores de 5 mm en el lóbulo inferior derecho, no comparables. Quistes pulmonares aislados de pequeño tamaño y leve enfisema paraseptal y centrolobulillar. Ha desaparecido el derrame pleural bilateral, actualmente laminar a izquierda. Corazón de tamaño normal. Pericardio sin alteraciones. Calcificaciones en arterias coronarias. Grandes vasos mediastínicos de trayecto y calibre normales. El tronco de la arteria pulmonar mide 27 mm. Ateromatosis del arco aórtico y aorta descendente. Han disminuido de tamaño las adenopatías mediastínicas e hiliares bilaterales, actualmente la de mayor tamaño hiliar derecha de 19 mm. Adenopatías axilares bilaterales de leve menor tamaño, hasta 30 mm. Esqueleto torácico sin lesiones.

Impresión diagnóstica:
Significativa disminución del vidrio esmerilado bilateral. Aparición de focos de condensación peribroncovasculares en los lóbulos superiores, inespecíficos, podrían corresponder a neumonía organizada. Adenopatías axilares y mediastínicas, de menor tamaño que en estudio previo. Nódulo pulmonar de lóbulo inferior izquierdo, inespecífico y sin cambios. Enfisema pulmonar. Ateromatosis aórtica y coronaria.